TOMOGRAFÍA COMPUTADA DE TÓRAX
DESCRIPCIÓN DE HALLAZGOS: Árbol tráqueo bronquial de calibre conservado, permeable. Grandes vasos mediastínicos de calibre y configuración habitual. No observo linfonodos mediastínicos aumentados de volumen. Campo pulmonar izquierdo se observa bien expandido, el derecho parcialmente colapsado. Se identifican focos de lleno alveolar en lóbulo superior derecho, medio derecho y basales del mismo lado, a izquierda se identifican algunos focos en la língula y en segmentos basales, compatibles probablemente con hemorragia alveolar o focos contusos, especialmente el ubicado en lóbulo superior derecho se asocia a fractura costal adyacente. Existe moderada cantidad de neumotórax a derecha. Atelectasias bibasales, mayor a derecha asociado a derrame pleural de moderada cuantía derecha y leve a izquierda. Múltiples fracturas costales a nivel de la segunda, tercera, cuarto, quinta y décima costillas de hemitórax derecho. Corazón de tamaño conservado.
IMPRESIÓN: Contusiones pulmonares bilaterales, mayor a derecha. Neumotórax derecho en moderada cuantía. Múltiples fracturas costales de parrilla costal derecha. Atelectasias bibasales mayor a derecha, asociado a derrame pleural.